TC DE TÓRAX
HALLAZGOS: Vía aérea principal permeable. No se observa focos de condensación ni nódulos pulmonares mayores de 3 mm. No se observa derrame pleural. Corazón de tamaño normal. Desarrollo de circulación colateral en el mediastino superior, posiblemente en contexto de trombosis antigua de vena innominada, previamente descrito. Calcificaciones parietales aórticas, en tronco supra-aórtico y en arterias coronarias. Linfonodos mediastínicos de tamaño normal. Aumento de tamaño de la glándula tiroides. Signos de esófago entero anastomosis, sin alteraciones circundantes. Esqueleto torácico sin lesiones destructivas.
IMPRESIÓN: Examen sin evidencias de diseminación secundaria. Resto del estudio sin variaciones significativas.